TC de tórax
Descripción de hallazgos: Árbol tráqueo-bronquial principal permeable. Grandes vasos mediastínicos de trayecto y calibre normal. Pulmones bien insuflados. Se observa compromiso difuso, con opacidades reticulares intralobulillares y en vidrio esmerilado, bronquiectasis y bronquioloectasias por tracción, de predominio basal y periférico. No se demuestra panalizacion. Enfisema paraseptal leve de predominio en lóbulos superiores Múltiples nódulos pulmonares, los mayores en segmento lateral de LID de 7 mm y en segmento anterior de LSD de 6mm No se observa derrame pleural. Adenopatias subcarinales de hasta 11 mm. Corazón de tamaño normal. Dilatación de esófago, asociado a nivel liquido-gas.
Impresión: Enfermedad pulmonar difusa, con fibrosis abundante, el patrón corresponde a NSIP fibrosa. Enfisema pulmonar leve. Dilatación esofágica. Nódulos pulmonares de naturaleza indeterminada.